Informe de TC de tórax

Hallazgos:
Árbol traqueo-bronquial principal permeable. Pulmones poco insuflados, opacidad basal posterior bilateral parcialmente revertida en prono, atribuible a hipoventilación. Superficies pleurales y pericardio sin alteraciones. Corazón de tamaño normal. Grandes vasos mediastínicos de trayecto y calibre normales. Leve ateromatosis calcificada en el aspecto inferior del arco aórtico. No se observan linfonodos mediastínicos mayores de 10 mm. Esqueleto torácico sin lesiones traumáticas ni infiltrativas evidentes. Catéter en el espesor del tejido subcutáneo de la pared torácica derecha.

Impresión:
Discreta ateromatosis cálcica aórtica.